TC de tórax
Descripción de hallazgos: Árbol tráqueo-bronquial principal permeable. Pulmones sin imágenes de condensación ni nódulos. Bandas atelectásicas bibasales. Grandes vasos mediastínicos de trayecto normal. Leve dilatación de aorta ascendente de 41 mm. Placas calcificadas en arterias coronarias. No se observa derrame pleural. No se observa linfonodos mediastínicos aumentados de tamaño. Corazón de tamaño normal, sin derrame pericardico. Disminución de tamaño del nódulo tiroideo izquierdo, mide 3,6 x 2,2 cm. Signos de espondilosis dorsal alta y media.
Impresión: Examen sin evidencias de diseminación intratorácica. Ateromatosis coronaria. Nódulo tiroideo izquierdo. Espondilosis dorsal.